Tomografía computada de tórax
Descripción de hallazgos: Árbol traqueo bronquial principal permeable. No se observan focos de condensación ni nódulos pulmonares de aspecto sospechoso. Se observa fino retículo hacia las regiones basales posteriores. Enfisema pulmonar paraseptal, centro acinar apical y basal derecho. No se observa derrame pleural. Corazón de tamaño normal. Pericardio sin alteraciones. Placas de ateroma calcificada, en vasos supra aórticos, aorta, identificándose una placa de aspecto ulcerado en relación al cayado aórtico. No se observan linfonodos mediastínicos mayores a 10 mm. Reservorio de quimioterapia en región pectoral derecha, con extremo distal ubicado en vena cava superior. No se observan lesiones óseas traumáticas ni destructivas en esqueleto óseo torácico.
Impresión diagnóstica: Examen sin evidencia de diseminación intratorácica de primario conocido. Enfisema pulmonar paraseptal y centro acinar apical y basal derecho. Ateromatosis aórtica de vasos supra aórticos, con placas de aspecto ulcerado a nivel del cayado aórtico.